DESCRIPCIÓN DE HALLAZGOS: Arbol traqueobronquial principal permeable. Numerosos nódulos distribuidos al azar en ambos campos pulmonares. El de mayor tamaño actualmente es de 7 mm ubicado en el segmento anterior del lóbulo superior izquierdo (en examen previo media 2 mm). respecto a examen previo estos han progresado tanto en numero como en tamaño. No se observa el foco en vidrio esmerilado descrito en examen previo. No se observan imágenes de condensación, derrame pleural ni neumotórax. No se observan linfonodos mediastínicos aumentados de tamaño. Grandes vasos mediastínicos de calibre normal, la aorta ascendente mide 27 mm y el tronco de la arteria pulmonar 24 mm. Corazón de tamaño normal. No se observa derrame pericárdico. Deformidad de arcos anteriores de la 1° a 4° costilla derecha y 3° a 4° izquierda, compatible con fracturas costales antiguas. Esqueleto óseo torácico sin lesiones líticas. Aumento de tamaño de la glándula suprarrenal izquierda, sin cambios significativos con respecto a examen previo.
IMPRESIÓN: Múltiples nódulos pulmonares compatibles con implantes. Aumento del tamaño suprarrenal izquierdo, sin cambios con respecto a examen previo.